Informe de TC de tórax

ANTECEDENTES CLINICOS: Examen pre-operatorio. Tráquea y bronquios permeables, de calibre normal. Signo de edema pulmonar intersticial caracterizado por engrosamiento de septos interlobulillares bronquiales y de cisuras menor y mayor. Leve derrame pleural bilateral mayor a derecha. Corazón aumentado significativamente de tamaño, especialmente las cavidades izquierdas. Prótesis valvular mitral mecánica. La aorta ascendente mide 30 mm. y la aorta descendente 24 mm. EL tronco de la arteria pulmonar principal mide 28 mm. Pericardio sin alteraciones. Linfonodo para traqueal derecho aumentado de tamaño, mide 16 mm., posiblemente reactivo. Suturas metálicas esternales.

Impresión:
Signos de edema pulmonar intersticial. Leve derrame pleural bilateral. Cardiomegalia. Válvula protésica mitral.